Informe de TC de tórax

Hallazgos:
Árbol traqueo bronquial principal permeable. Campos pulmonares sin imágenes de condensación. Pequeños nódulos pulmonares de 4 mm en el lóbulo inferior derecho y lóbulo superior derecho. Superficies pleurales y pericardio sin alteraciones. Grandes vasos mediastínicos de trayecto y calibre normal. Corazón de tamaño normal. No se observan linfonodos mediastinos aumentados de tamaño. Esqueleto torácico sin lesiones destructivas evidentes.

Impresión:
Examen sin hallazgos significativos.